TC DE TÓRAX

DESCRIPCIÓN DE HALLAZGOS:
Arbol traqueo bronquial principal permeable, con algunas secreciones en relación a la tráquea media. No se observan imágenes de condensación. Nódulo calcificado del lóbulo inferior izquierdo de 3 mm, de aspecto benigno. Algunas opacidades poligonales y lineales mal definidas principalmente en base derecha, que pueden corresponder a pequeños focos atelectásicos o impactación mucosa. No se observan nódulos sospechosos. Pericardio sin alteraciones. Dos engrosamientos focales de la pleura derecha posterior de hasta 4 mm de grosor, de carácter inespecífico. Tenue patrón reticular del LSI, adyacente a una pequeña área de engrosamiento pleural, de aspecto inespecífico. Pequeña banda atelectásica de língula superior. Corazón de tamaño normal. Vasos mediastínicos de calibre y trayecto conservado con placas ateromatosas calcificadas de pared aórtica. No se observan linfonodos aumentados de tamaño en el mediastino. Linfonodos periesofágicos inferiores levemente aumentados de tamaño de hasta 7 mm. Nódulo tiroideo del lóbulo izquierdo, hipodenso de 8 mm. Irregularidad del segundo, tercer y cuarto arco costal anterior izquierdo, que pueden corresponder a fracturas antiguas. No se observan lesiones óseas destructivas en el esqueleto torácico.

IMPRESIÓN:
Adenopatías periesofágicas. Engrosamientos pleurales derechos de carácter inespecífico. Nódulo tiroídeo izquierdo.